TC de tórax
Hallazgos: Tráquea y bronquios permeables, de calibre normal. Pequeños nódulos pulmonares sin cambios al comparar con estudios previos. No se han agregado otros nódulos. No se observa focos de condensación. Superficies pleurales normales, sin derrame. Corazón y grandes vasos sin cambios. No se observan linfonodos hiliares o mediastínicos aumentados de tamaño. No se identifican lesiones óseas.
Impresión: Nódulos pulmonares estables al comparar con estudios previos.